TOMOGRAFÍA COMPUTADA DE TÓRAX
HALLAZGOS: No se observan defectos de llene vascular pulmonar sugerentes de trombos. Arteria pulmonar a nivel de la bifurcación de calibre normal, mide 24 mm. Cámaras cardiacas de tamaño normal. No hay derrame pericárdico. Extensas calcificaciones parietales aorto-coronarias. Válvula aórtica protésica. Aterosclerosis aórtica. No se observan engrosamientos parietales sugerentes de cambios inflamatorios. Atelectasia adyacente a la pared aórtica en el LII. Cambios post-cirugía de revascularización en aorta ascendente. By-pass permeables. Aorta torácica con las siguientes medidas: Segmento Medida (mm) Anillo valvular aórtico 22 Porción sinusal 30 Unión sino-tubular 29 Aorta ascendente (maxima) 39 Aorta descendente (máximo) 24 Árbol tráqueo-bronquial principal permeable. Pulmones moderadamente insuflados, sin imágenes de condensación ni nódulos. Bandas atelectásicas en ambos lóbulos inferiores. Dos pequeños quistes aéreos enfisematosos. No se observan adenopatías mediastínicas, hiliares ni de la pared torácica. Derrame pleural laminar bilateral. Catéter venoso subclavio derecho con extremo en vena cava superior. Sonda de gastrostomía con extremo en cuerpo gástrico. Vesícula distendida, de pared fina, con un cálculo calcificado de 23 mm. Quiste renales. Esqueleto torácico sin hallazgos relevantes que consignar.
IMPRESIÓN: Examen sin signos sugerentes de arteritis. Ateromatosis cálcica aorto-coronaria Mínimo derrame pleural bilateral.